DESCRIPCIÓN DE HALLAZGOS:
Vía aérea central permeable, con secreciones en el lumen de la tráquea y bronquio fuente izquierdo. Condensación y atelectasia de los lóbulos inferiores. Moderado derrame pleural bilateral. No se observa neumotórax. Grandes vasos mediastínicas de trayecto y calibre conservados. Leve aumento de diámetro del ventrículo izquierdo. Leve derrame pericárdico. Linfonodos mediastínicos de tamaño normal. Catéter venoso yugular derecho con extremo en vena cava superior. Sonda enteral con extremo infradiafragmático.

IMPRESIÓN DIAGNÓSTICA:
Condensación y atelectasia de los lóbulos inferiores. Moderado derrame pleural bilateral y leve derrame pericárdico. Leve dilatación del ventrículo izquierdo.